TC de tórax
Hallazgos: Artefacto por movimiento respiratorio, que degrada la calidad del estudio. Vía aérea principal permeable. Leve enfisema paraseptal bilateral. Han desaparecido los focos de atenuación en vidrio esmerilado presentes en el examen anterior. La imagen nodular subpleural basal derecha ha disminuido de tamaño, actualmente se observa como una pequeña opacidad triangular de base pleural de 7 mm. Las superficies pleurales están lisas, sin derrame. Corazón de tamaño normal. Calcificaciones coronarias. Grandes vasos del mediastino de calibre normal. No se observa linfonodos mediastínicos aumentados de tamaño. Sonda enteral con extremo en antro gástrico. Catéter venoso central subclavio izquierdo con extremo en vena cava superior. Esqueleto torácico sin alteraciones significativas.
Impresión: Resolución de los focos de atenuación en vidrio esmerilado del lóbulo superior derecho. Lesión nodular pulmonar basal derecha de significativo menor tamaño. Enfisema pulmonar. Ateromatosis coronaria.